Tomografía computada de tórax

Hallazgos:
Árbol tráqueo-bronquial principal permeable. Grandes vasos mediastínicos de trayecto y calibre normal. Pulmones bien insuflados, sin signos de neumotórax. Se observan múltiples opacidades centrolobulillares en vidrio esmerilado que predominan en los vértices de ambos campos pulmonares. Nódulo de 4 mm en el segmento apical del lóbulo superior derecho. Nódulo calcificado de 4 mm en el segmento basal lateral del lóbulo inferior izquierdo. No se observan áreas de condensación ni panalización. No se observan signos de derrame pleural. Linfonodos pretraqueales y prevasculares menores a 10 mm. Se observa un linfonodo pre aortico de 9 mm que conserva su hilio graso. Corazón de tamaño normal.

Impresión diagnóstica:
Los hallazgos descritos pueden estar en el contexto de una bronquiolitis respiratoria, entidad relacionada al habito tabáquico. Nódulo pulmonar de naturaleza indeterminada, de estimarse necesario, controlar con tomografía computada de tórax sin contraste en un año. Nódulo calcificado basal izquierdo, de aspecto benigno.